Tomografía computada de tórax
Hallazgos: Se logra adecuada opacificación de la arteria pulmonar y sus ramas principales. No se evidencia defectos de llene sugerentes de tromboembolismo pulmonar hasta sus ramas segmentarias principales. La arteria mantiene su calibre normal, mide aproximadamente 2.5 cm. Moderado derrame pleural bilateral asociado a la presencia de condensación atelectásica bibasal mayor a izquierda. En el parénquima se observan múltiples imágenes de compromiso alveolar e intersticial a nivel central, peribronquial, que predominan hacia los ápices. Corazón de tamaño normal. No hay evidencias de derrame pericárdico. Adenopatías axilares, infraclaviculares y cervicales bajas.
Impresión: Examen negativo para tromboembolismo pulmonar actual. Los hallazgos descritos a nivel del parénquima pulmonar pueden estar en el contexto de un cuadro infeccioso actual. Derrame pleural bilateral, asociado a condensación atelectásica bibasal mayor a izquierda. Adenopatías axilares, cervicales e infraclaviculares.